Tomografía computada de tórax

Hallazgos:
Vía aérea principal permeable. Extensa panalización macroquística pulmonar bilateral de predominio basal, periférica, asimétrica, mayor a derecha, estable desde el último examen. En varios de los quistes del lóbulo inferior derecho se observa imágenes de nodulares endoluminales que se ubica en zonas gravitatorio dependientes, con semiluna aérea hacia anterior y otras de menor tamaño en el lóbulo inferior izquierdo. Los focos de condensación descritos en examen previo actualmente corresponden a focos de vidrio esmerilado, especialmente en el lóbulo superior derecho y han aparecido focos de vidrio esmerilado en la língula peribroncovasculares. No se observa nódulos pulmonares de carácter sospechoso. No se observa derrame pleural. Calcificación gruesa basal izquierda. Leve dilatación del tronco arterial pulmonar, mide 20 mm. Aorta torácica con extensas calcificaciones parietales, así como en troncos supraaórticos. Linfonodos mediastínicos levemente aumentados de tamaño hasta 10 mm. Corazón de tamaño normal. Calcificaciones coronarias, el anillo mitral y velos de la válvula aórtica. Gran hernia hiatal con ascenso de fondo parte del cuerpo gástrico al tórax. No se observa lesiones óseas agresivas. Fractura y esclerosis del cuerpo vertebral T8, con preservación del muro posterior vertebral. Mínimo acuñamiento cuerpo vertebrales dorsales inferiores.

Impresión:
Enfermedad pulmonar difusa fibrosa compatible con UIP, estable, con imágenes en los lóbulos inferiores compatibles con micetomas. Focos de vidrio esmerilado en lóbulos superiores de aspecto inflamatorio, pueden ser de origen infeccioso o traducir exacerbación. Dilatación de la arteria pulmonar. Adenopatías mediastínicas. Ateromatosis aortocoronaria. Gran hernia hiatal. Fractura vertebral dorsal.